Informe de TC de tórax
Descripción de hallazgos: Vía aérea principal permeable, con engrosamiento difuso de sus paredes. Derrame pleural bilateral moderado, con densidad de agua, sin signos de loculación. Atelectasia parcial de los lóbulos inferiores. No se observa nódulos de carácter sospechoso. Leve enfisema pulmonar de predominio centrolobulillar. Grandes vasos mediastínicos de calibre conservado, extensas calcificaciones parietales aórticas en troncos supraaórticos. Calcificaciones vasculares en pared torácica. Corazón de tamaño conservado, leve cantidad de líquido pericárdico. Extensas calcificaciones en arterias coronarias. No se observaron adenopatías. Glándula tiroides heterogénea. Catéter central derecho con extremo distal en vena cava inferior. Acuñamiento de cuerpo vertebrales L1 y L, también hay fracturas de cuerpos vertebrales cervicales inferiores y dorsales superiores, con fusión de algunos de ellos y leve pérdida de alineamiento del muro posterior vertebral. Secuelas de fractura del tercio proximal del cuerpo del esternón y de arcos costales anteriores bilaterales. Atrofia renal bilateral. Nódulo exofítico renal izquierdo de 15 mm espontáneamente hiperdenso.
Impresión: Derrame pleural bilateral moderado. Leve derrame pericárdico. Extensa ateromatosis aortocoronaria. Enfisema pulmonar.